Hallazgos: Árbol traqueobronquial principal permeable. Nódulos sólidos de 8mm en segmento lateral del lóbulo medio (imagen 155) y de 5 mm en segmento superior del lóbulo inferior izquierdo (Imagen 114). Nódulos en vidrio esmerilado de 14 mm en segmento anterior del lóbulo superior derecho (Imagen 127), de 7 mm en segmento superior del lóbulo inferior derecho (imagen 125), de 5 mm en el segmento basal lateral del lóbulo inferior derecho (207) y de 5 mm en segmento lateral del lóbulo inferior izquierdo (Imagen 172). Trazas de enfisema centrolobulillar y enfisema paraseptal leve. No se observa focos de condensación. Superficies pleurales y pericardio sin alteraciones. Calcificaciones pleurales apicales bilaterales. Corazón de tamaño normal, con placas de ateroma calcificadas en arteria coronaria izquierda. Placas calcificadas y no calcificadas en aorta y vasos supraórticos. En el trayecto ascendente de la arteria subclavia izquierda se observa placa calcificada que determina estenosis menor del 50%. Linfonodos mediastínicos de tamaño normal. Pequeña hernia hiatal por deslizamiento. Lesión osteolítica insuflativa en L2, con compromiso de los elementos posteriores. Muy tenues focos escleróticos en arcos costales derechos, inespecíficos. Cálculos calcificados en la vesícula biliar.
Impresión: Nódulos pulmonares sólidos y subsólidos bilaterales, de naturaleza indeterminada. Se sugiere controlar en tres a seis meses. Enfisema pulmonar leve. Lesión ósea lítica de aspecto agresivo en L2. Ateromatosis aortocoronaria y supraaórtica. Colelitiasis. Pequeña hernia hiatal.